Informe de TC de tórax

Hallazgos:
Árbol traqueo-bronquial principal permeable. Pulmón izquierdo con disminución de su volumen y distorsión de su arquitectura. Patrón septal bilateral, con opacidades reticulares y elementos de fibrosis de predominio subpleural y hacia las bases, caracterizados por bronquiectasias y bronquiolectasias por tracción y engrosamiento de la pared bronquial, de predominio a izquierda, que no han variado significativamente en tamaño ni extensión, aunque algunas presentan mayor densidad. Se asocian a dicho patrón algunas imágenes en vidrio esmerilado. Nódulos de 4 mm en el segmento superior del lóbulo inferior derecho (IM72/SE2) y de 3 mm en el segmento lateral del LM (IM85/SE2), sin cambios respecto a examen previo. No se observa derrame pleural. Material de sutura pulmonar derecho. Pericardio sin alteraciones. Corazón de tamaño algo aumentado. Grandes vasos mediastínicos de trayecto y calibre normales. No se observan linfonodos mediastínicos aumentados de tamaño. Esqueleto torácico sin lesiones.

Impresión:
Signos de fibrosis pulmonar, con patrón de posible UIP, estable respecto a TC previo. Nódulos pulmonares derechos de aspecto indeterminado.